Descripción de hallazgos: Tráquea y bronquios principales permeables. Engrosamiento bronquial y pequeñas opacidades de relleno alveolar de predominio periférico en el segmento basal lateral del lóbulo inferior izquierdo. En relación a este segmento pulmonar, se observan nódulos centrolobulillares que adquieren la configuración de árbol en brote. Pequeño engrosamiento pleural de aspecto nodular en la pared anterior de la base pulmonar derecha. Corazón de tamaño normal. Pericardio sin alteraciones. Grandes vasos mediastínicos de trayecto y calibre normales. El tronco de la arteria pulmonar mide 30 mm. Adenopatías mediastínicas e hilares bilaterales de mayor tamaño a derecha, donde tiende a formar un conglomerado. Estas adenopatías son homogéneas, sin signos de necrosis. No presentan realce periférico. Esqueleto torácico sin lesiones traumáticas ni infiltrativas evidentes.
Impresión: Adenopatías hiliares y mediastínicas, de mayor tamaño a derecha. Opacidades en vidrio esmerilado y nódulos centrolobulillares con configuración en árbol en brote en el segmento lateral del LII, de aspecto inflamatorio- infeccioso. La presencia de adenopatías confluentes hacen sospechar una enfermedad linfoproliferativa, sin embargo los signos de bronquiolitis a izquierda no permiten descartar la TBC.